Tomografía computada de tórax

Descripción de hallazgos:
Árbol traqueo-bronquial principal permeable. No se observa imágenes de condensación Nódulo sólido que mide 16 mm en el segmento ápico-posterior del LSI, con aumento significativo de tamaño con respecto a examen previo. (Imagen 40) Nuevos nódulos sólidos de 6 mm en el segmento lateral del LSD (imagen 99) y 12 mm en el segmento medial del LID (imagen 252). Estos dos últimos lesiones puntiformes previamente. Nódulos sólidos calcificados que mide menos de 4 mm, de aspecto benignos. Vidrio esmerilado periférico bilateral basal asociado a pequeñas atelectasias subsegmentarias bibasales. Superficies pleurales y pericardio sin alteraciones. Corazón de tamaño normal. Pequeña calcificación en el tronco braquiocefálico. Grandes vasos mediastínicos de trayecto y calibre normales. No se observan linfonodos mediastínicos aumentados de tamaño. Ganglio hiliar derecho aumentado de tamaño, sin cambios. Esqueleto torácico sin lesiones traumáticas ni infiltrativas evidentes. Adenopatía cervical inferior izquierda sin cambios significativos.

Impresión:
Aumento de tamaño de nódulos pulmonares. Adenopatía hiliar derecha sin cambios. Adenopatía cervical inferior izquierda sin cambios significativos. Vidrio esmerilado asociado a atelectasias subsegmentarias basal derecha inespecífico, posiblemente inflamatorio.